TC de tórax

Hallazgos:
Traquea y bronquios permeables, de calibre conservado. Enfisema pulmonar centrolobulillar y paraseptal mayor en los lóbulos superiores. No se observan focos de condensación ni nódulos sospechosos de lesiones secundarias. No se observa derrame pleural. Grandes vasos del mediastino de trayecto y calibre conservados. Placas de ateroma calcificadas en la pared aórtica y arterias coronarias. Corazón de tamaño normal. Pericardio sin alteraciones. Linfonodos mediastínicos e hiliares de tamaño normal. No se observan adenopatías supraclaviculares o axilares. Importante engrosamiento asimétrico de la vía aérea en la región supraglótica. Cartílago tiroides, cricoides y hioides de estructura normal. No se observan lesiones óseas destructivas.

Impresión diagnóstica:
Examen sin hallazgos sugerentes de diseminación secundaria en el tórax. Engrosamiento de la vía aérea en la región laringea de aspecto neoplásico.